INFORME DE TC DE TÓRAX
DESCRIPCIÓN DE HALLAZGOS: Tráquea y bronquios principales permeables. Pulmones adecuadamente insuflados, de volumen y arquitectura normal. Tenues opacidades centrolobulillares en vidrio esmerilado agrupadas en lóbulo inferior derecho, y en menor medida en lóbulo inferior izquierdo. No observo nódulos pulmonares sospechosos. Superficies pleurales, pericardio sin alteraciones. Corazón y grandes vasos mediastínicos calibre y trayecto normal, en este estudio no contrastado no se demostró linfoadenopatías mediastínicas. No observo lesiones óseas destructivas.
IMPRESIÓN DIAGNÓSTICA: Focos de bronquiolitis en lóbulos inferiores.